INFORME DE TC DE TÓRAX
HALLAZGOS: Examen técnicamente adecuado, con buena opacificación de la arteria pulmonar y sus ramas. No se observan defectos de llene en el árbol arterial pulmonar compatibles con trombos. Tronco de la arteria pulmonar de 22 mm de diámetro. Cámaras cardiacas de tamaño conservado, con relación VD/VI < 1. Grandes vasos mediastínicos de calibre conservado. No se identifican adenopatías mediastínicas. No se observa derrame pleural. Pericardio sin alteraciones. En el espesor del tejido adiposo epipericárdico izquierdo se identifica una imagen ovalada con densidad de partes blandas en la periferia, de 30 mm de diámetro mayor, con densidad central de tejido adiposo, que impresiona corresponder a un foco de necrosis grasa. Vía aérea principal permeable con leve engrosamiento bronquial difuso bilateral y escasas imágenes de impactación mucosa. Atelectasias subsegmentarias bibasales. No se identifican focos de condensación categóricos ni nódulos pulmonares mayores de 5 mm. Esqueleto torácico sin lesiones infiltrativas.
IMPRESIÓN DIAGNÓSTICA: Sin evidencia de tromboembolismo pulmonar. Leve engrosamiento bronquial difuso bilateral e imágenes de impactación mucosa, sugerentes de compromiso inflamatorio-infeccioso de la vía aérea principal, con atelectasias subsegmentarias bibasales. Imagen sugerente de necrosis grasa focal epipericárdica izquierda.